TOMOGRAFÍA COMPUTADA DE TÓRAX
HALLAZGOS: Vía aérea traqueo bronqueal permeable. Múltiples imágenes nodulares que se comparan con exámenes de Octubre y Diciembre del 2014, y no presentan cambios. No han aparecido nuevos nódulos. Superficies pleurales y mediastínicas sin alteraciones. Corazón de tamaño normal. Grandes vasos mediastínicos de trayecto y calibre normales. Arteria subclavia derecha de trayecto algo elogando. El tronco de la arteria pulmonar mide 22 mm. y la aorta ascendente mide 30 mm. No se observan adenopatías mediastínicas mayores a 10 mm. Esqueleto óseo sin alteraciones destructivas. Nódulos tiroideos ístmico y de lóbulo derecho, más evidentes que en estudios previos.
IMPRESIÓN: Nódulos pulmonares estables. Nódulos tiroideos.